INFORME DE TC DE TÓRAX

HALLAZGOS:
Árbol traqueo bronquial principal permeable. Pulmones sin imágenes de condensación. Densidades micronodulares centrolobulillares en los lóbulos superiores, posiblemente en relación con hábito tabáquico. Algunas áreas de enfisema centrolobulillar en los lóbulos inferiores. Derrame pleural laminar derecho y leve a izquierda. Focos de engrosamiento pleural calcificados en los lóbulos superiores, inespecíficos. Grandes vasos mediastínicos de calibre y trayecto habitual. Placas de ateroma calcificadas en aórticas y en troncos supraaórticos Corazón de tamaño normal. Calcificaciones en arterias coronarias. Leve derrame pericárdico. Algunos linfonodos mediastínicos menores de 10 mm. Masa abdominal heterogénea en hipocondrio y flanco izquierdos. Lesiones focales hepáticas hipervasculares. Dilatación de vía biliar intra y extrahepática. Leve a moderada cantidad de líquido libre peritoneal.

IMPRESIÓN:
Derrame pleural leve a izquierda y laminar a derecha. Leve derrame pericárdico. Ateromatosis cálcica aórtica, de troncos supraaórticos y arterias coronarias. Enfisema pulmonar leve. Masa peritoneal izquierda de aspecto neoplásico, asociada a lesiones focales hepáticas hipervasculares de aspecto secundario y líquido libre peritoneal.